Hallazgos: Árbol traqueo bronquial principal permeable. Lobectomía superior derecha. Pequeño foco de condensación periférico en el segmento basal anterior del lóbulo inferior derecho. Densidades lineales de aspecto residual en el segmento superior del lóbulo inferior izquierdo, con algunas bronquiectasias y bronquiolectasias por tracción. También se observa algunas densidades lineales de aspecto residual en los segmentos basales del lóbulo inferior izquierdo. Placas calcificadas en las paredes aórticas. No se observan linfonodos mediastínicos aumentados de tamaño. Cámaras cardíacas de tamaño normal. Calcificaciones en arterias coronarias. Electrodos marcapasos en aurícula derecha y ventrículo derecho.
Impresión: Pequeño foco de condensación en el lóbulo inferior derecho, compatible con un foco neumónico.